TC de tórax
Hallazgos: Árbol traqueo-bronquial principal permeable. Pulmones adecuadamente insuflados, sin imágenes de condensación. Se identifican algunos nódulos sólidos en el lóbulo superior derecho de 3 mm (Imagen 47 y 67), de 7 mm (Imagen 53) y de 6 mm (Imagen 59). Nódulo sólido de 3 mm en el segmento superior del lóbulo inferior derecho (imagen 95).y de 5mm en língula (imagen 135) En el segmento posterior del LSD se identifican nódulos agrupados y parcialmente calcificados, que en conjunto miden hasta 12 mm en el eje mayor (Imagen 55), asociados a una banda parenquimatosa gruesa, de aspecto cicatricial. Mínimo enfisema centrolobulillar de predominio en lóbulos superiores. No se observa derrame pleural. Corazón de tamaño normal. Pericardio sin alteraciones. Grandes vasos mediastínicos de trayecto y calibre normales. No se observan linfonodos mediastínicos aumentados de tamaño. Esqueleto torácico sin evidencia de lesiones traumáticas ni destructivas evidentes. Cambios degenerativos multisegmentarios de la columna vertebral.
Impresión: Nódulos pulmonares sólidos, de naturaleza indeterminada. Mínimo enfisema pulmonar. Banda pleuroparenquimatosa y nódulos calcificadas apicales derechos, de aspecto secuelar.